Tomografía computada de tórax

Hallazgos:
Cerclaje de alambre esternal, reforzado con alambres continuos, los fragmentos de la esternotomía presentan una separación a nivel proximal que alcanza 8 mm., ya no se observa gas en relación a esternotomia. Hay líquido laminar y algunas burbujas de gas en la región retroesternal. Corazón aumentado de tamaño, leve derrame pericárdico. Aorta torácica con calcificación parietal especialmente en el arco y segmento descendente. Traquea y bronquios principales permeables. Pulmones poco insuflados, algunas opacidades reticulares y escasos quistes subpleurales en ambos campos. Atelectasia en gran parte del lóbulo inferior izquierdo, de aspecto pasiva- compresiva, con bronquios respectivos permeables. Derrame pleural izquierdo, de moderada cuantía con un espesor aproximado de 34 mm y una densidad espontánea cercana a la del agua.

Impresión diagnóstica:
Moderado derrame izquierdo, asociado a atelectasia de los segmentos basales, mayor que en estudio previo. Cambios post quirúrgicos de esternotomía, con las características descritas. No se han agregado imágenes de colección esternal.